Hallazgos:
Árbol traqueo bronquial principal permeable. Parénquima pulmonar sin imágenes de condensación. Enfisema pulmonar leve. Persiste en el segmento posterior del lóbulo superior derecho, con menor densidad y tamaño, pequeño nódulo de 3 mm (imagen 49). No han aparecido nuevos nódulos. Algunas imágenes de impactación mucosa parcial a nivel del bronquio segmentario anterior del lóbulo medio. Algunas bandas atelectásicas del lóbulo medio. Corazón de tamaño normal. No se observa derrame pericárdico. Grandes vasos mediastínicos son de trayecto y calibre conservado. No se observan linfonodos mediastínicos aumentados de tamaño. No se observa derrame pleural. Fractura antigua del tercer arco costal izquierdo. No se observa otras lesiones óseas destructivas del esqueleto torácico. Reservorio de quimioterapia en tejido subcutáneo sobre pectoral mayor derecho, con extremo distal de catéter a nivel de vena cava superior.

Impresión:
Nódulo pulmonar derecho estable.